TC de tórax

Hallazgos:
Examen técnicamente adecuado, con buena opacificación de la arteria pulmonar y sus ramas. No se observan defectos de llene en el árbol arterial pulmonar compatibles con trombos. Tronco de la arteria pulmonar de 30 mm de diámetro. Cámaras cardiacas de tamaño conservado, con relación VD/VI < 1. Ateromatosis cálcica de las arterias coronarias. Aorta ascendente de trayecto elongado, Extensa ateromatosis del cayado aórtico y de la aorta descendente, Adenopatía subcarinal derecha, de hasta 13 mm. Extenso enfisema paraseptal y centrolobulillar. No se observa derrame pleural ni pericárdico. Han aparecido opacidades en vidrio esmerilado y focos de relleno alveolar en el lóbulo inferior derecho, más prominente hacia sus segmentos basales, en conjunto configuran un patrón de morfología empedrado, asociado a gran colección con contenido de densidad hemática, con nivel hidroaéreo en su interior que mide 86 x 50 x 108 mm, en sus ejes transverso, anteroposterior y longitudinal respectivamente, no visible en examen previo. Esqueleto torácico sin lesiones traumáticas. Las Imágenes del hemiabdomen superior se identifica parcialmente dilatación aneurismática de la aorta abdominal, con prótesis endovascular de hasta 56 mm en su eje anteroposterior.

Impresión:
Signos sugerentes de hemorragia alveolar del lóbulo inferior derecho, asociada a colección de aspecto hemático, de reciente aparición. Extenso enfisema pulmonar. Adenopatía subcarinal derecha, de aspecto inespecífico. Ateromatosis aorto - coronaria. Dilatación aneurismática de la aorta abdominal